Tomografía computada de tórax
Hallazgos: Árbol traqueobronquial principal permeable. Pulmones adecuadamente insuflados. No se observan foco de consolidación. Nódulo de 4 mm en segmento posterior del lóbulo inferior derecho (imagen 195), sin cambios. No se observa nuevos nódulos pulmonares. Superficies pleurales y pericardio sin alteraciones. Corazón de tamaño normal. Grandes vasos mediastínicos de calibre y trayecto normal, con calcificación de la pared aórtica.
Impresión: Nódulo pulmonar de comportamiento benigno (estable en periodo superior a 2 años). Ateromatosis aórtica.